TOMOGRAFÍA COMPUTADA DE TÓRAX
DESCRIPCIÓN DE HALLAZGOS: Vía aérea principal permeable. Nódulos pulmonares derechos calcificados sin cambios (imagen 26 y 56). No han aparecido nuevos nódulos. Engrosamientos pleurales bilaterales, secundarios a pleurodesis, sin cambios. Corazón de tamaño normal. Pericardio sin alteraciones. Grandes vasos hiliares y mediastínicos de trayecto y calibre conservado. Ateromatosis calcificada aortocoronaria y de troncos supraaórticos. Los linfonodos mediastínicos prevasculares y retrotraqueal han aumentado de tamaño, el de mayor crecimiento, prevascular, medía 6 mm y ahora mide 11 mm. Adenopatías axilares izquierdas y retrocrural derecha de mayor tamaño, hasta 23 mm. Esqueleto torácico sin evidencias de lesiones infiltrativas. Espondilosis dorsal. Tornillo de osteosíntesis en cabeza humeral derecha. Catéter con extremo distal en vena braquiocefálica izquierda.
IMPRESIÓN: Adenopatías mediastínicas y axilares de mayor tamaño. Resto del examen sin cambios significativos.